Tomografía computada de tórax
Descripción de hallazgos: Se realiza adquisición helicoidal desde los ápices a las bases pulmonares posterior a la administración de medio de contraste endovenoso. Se obtiene adecuada opacificación de la arteria pulmonar y ramas hasta el nivel subsegmentario. No se identifican defectos de llene sugerentes de tromboembolismo. Corazón de tamaño normal, sin desviación septal. Relación VD/VI es menor a 1. El diámetro de la arteria pulmonar a nivel de la bifurcación es de 22 mm. Aorta ascendente mide 23 mm y aorta descendente mide 20 mm, todos en límites normales. Árbol tráqueo bronquial principal permeble. Pequeño traqueocele a nivel del tercio superior de la tráquea. Adenopatías a nivel paratraqueales, subcarinal e hiliares de hasta 21 mm de diámetro menor (subcarinal), algunasde ellas con calcificación central pequeña. En el parénquima pulmonar no se identifican signos de condensación, nódulos ni masas. No se observa derrame pleural ni neumotórax.
Impresión: Examen sin evidencias de tromboembolismo pulmonar agudo. Adenopatías mediastínicas e hiliares de naturaleza indeterminada.